Tomografía computada de tórax
Descripción de hallazgos: Árbol traqueo bronquial principal permeable. Pulmones adecuadamente insuflados. No se observan imágenes de condensación. Nódulo poligonal en el lóbulo inferior izquierdo, sólido, de forma triangular, mide 8 mm (imagen 230). Pequeñas opacidades intersticiales con vidrio esmerilado subpleurales basal-lateral izquierda. Enfisema centrolobulillar y paraseptal leve de predominio de segmentos inferiores. Superficies pleurales y pericardio sin alteraciones. Corazón de tamaño normal. Grandes vasos mediastínicos de calibre y trayecto conservados. Pequeñas placas de ateroma calcificadas en el arco aórtico. No se observan linfonodos mediastínicos aumentados de tamaño. Fracturas de los arcos costales posteriores desde la cuarta a octava costilla con signos de consolidación y elementos de cerclaje. Destacando discontinuidad parcial del cerclaje en la octava costilla, sin signos de fractura actual. Signos degenerativos costofacetarios, mayor izquierda. El arco anterior de la tercera costilla derecha es bifido.
Impresión diagnóstica: Fracturas costales antiguas con signos de consolidación. Cambios degenerativos costofacetarios mayor izquierda. Nódulo pulmonar de aspecto indeteminado, se sugiere controlar. Enfisema pulmonar, signos de bronquiolitis respiratoria con discreta fibrosis.